Descripción de hallazgos: Árbol traqueo-bronquial principal permeable, con escasas secreciones traqueales. Leve engrosamiento de las paredes bronquiales. Han regresado casi completamente las opacidades en vidrio esmerilado peribronquiales en ambos pulmones, persistiendo sin variaciones la condensación basal anterior derecha y las atelectasias subsegmentarias bibasales. Pequeño nódulo de 4 mm pericisural derecho, con aspecto de linfonodo, sin cambios. Superficies pleurales y pericárdica sin alteraciones. No ha aparecido derrame significativo. Corazón de tamaño normal. Aorta torácica de trayecto y calibre conservados. El tronco de la arteria pulmonar mide 30 mm, sin cambios. No se observa adenopatías mediastínicas aumentadas de tamaño. No hay modificaciones en las múltiples lesiones óseas líticas del esqueleto torácico ni en las fracturas por aplastamiento descritas previamente.
Impresión: Persistencias del foco de condensación basal derecho con regresión de las opacidades en vidrio esmerilado peribronquiales bilaterales. Resto del estudio sin variaciones significativas.